HALLAZGOS:
Pulmones poco insuflados. Se retira el tubo traqueal. Vía aérea principal permeable, con algunas secreciones traqueales. Engrosamiento bronquial en lóbulos inferiores y de predominio basal izquierdo, donde además se identifican las densidades nodulares centrolobulillares agrupadas que han disminuido significativamente respecto a estudio previo. No se observa derrame pleural. Prácticamente se ha resuelto neumotórax bilateral. Corazón y vasos del mediastino sin cambios. Ha disminuido el neumomediastino y el enfisema de partes blandas cervical y pectoral, observando escasas burbujas aéreas. No han aparecido colecciones en mediastino. Linfonodos mediastínicos menores de 10 mm. Se ha retirado una de las sondas enterales. La otra sonda avanzada al abdomen. Se retira el catéter venoso central derecho. Se instalado un catéter venoso central de inserción periférica izquierdo, con extremo distal en vena cava superior. Persisten algunos cambios edematosos de las partes blandas cervicales inferiores. El resto del examen sin cambios significativos.